Informe de TC de tórax

Hallazgos:
Corazón aumentado de tamaño. Aorta torácica y arteria pulmonar de características normales. Adenopatías para traqueales inferiores, región sub pulmonar, paratraqueales superiores y el hilio pulmonar derecho, de hasta 12 mm no confluentes. No observo masas mediastínicas. Pulmones de volumen normal, presentando moderado enfisema de distribución preferente centro lobulillar y predominio en lóbulo superiores, gruesas bandas atelectásicas bi basales. A derecha se observa varios nódulos pulmonares, de aproximadamente 5 mm cada uno, de ubicación subpleural que podrían corresponder a linfonodos, el de mayor tamaño se ubica en el segmento basal lateral del lóbulo inferior derecho y mide 6 mm. Tráquea y vía aérea central permeables.

Impresión:
Adenopatías mediastínicas. Múltiples nódulos pulmonares de aspecto indeterminado.